TC DE TÓRAX
DESCRIPCIÓN DE HALLAZGOS: Tráquea y bronquios principales permeables. Pulmones sin imágenes de condensación ni nódulos mayores a 5 mm. Pequeños granulomas calcificados derechos. Opacidad nodular en segmento basal posterior del lóbulo inferior izquierdo de 3 mm (imagen 229), en relación a una estructura broncovascular, que puede corresponder a un pequeño foco de impactación mucosa, sin cambios con respecto estudio previo. Bandas atelectásicas subsegmentaria basal izquierda, en língula y apical derecha. Superficies pleurales y pericardio sin alteraciones. Corazón de tamaño normal. Calcificaciones en vasos coronarios izquierdos. Grandes vasos mediastínicos de trayecto y calibre normales. No se observan linfonodos mediastínicos aumentados de tamaño. Esqueleto torácico sin lesiones de aspecto infiltrativo ni destructivo evidentes. Cambios degenerativos en columna dorsal.
IMPRESIÓN DIAGNÓSTICA: Examen sin evidencias de diseminación secundaria intratoracica. Ateromatosis coronaria.